Tomografía computada de tórax

Hallazgos:
Árbol traqueo-bronquial principal permeable. Masa de aspecto neoplásico apical derecha de 6.3 x 3.9 cm en el planop axial, de contornos lobulados y espiculados, con imágenes aéreas sugerente de cavitación, que contacta con la superficie pleural, sin signos de invasión de la pared. Otros nódulos grandes se observan en el segmento anterior del LSD, periférico, de 21 mm, segmento lateral del lóbulo medio de 24 mm, cavitado, y en la base izquierda de 22 mm, espiculado. Además se observan otros nódulos de menor tamaño en ambos pulmones. Enfisema paraseptal de predominio de lóbulos superiores. Engrosamiento intersticial con patrón reticular intralobulillar de distribución periférica y predominio en ambas bases asociado a broquiolectasias y bronquiectasias por tracción. Sin zonas de panalización evidentes. Atelectasia del segmento basal posterior del LII asociada a discreta tracción del bronquio segmentario. Derrame pleural izquierdo laminar y discreto derrame pericardico. Corazón aumentado de tamaño, con dilatación del VD e indice VD/VI mayor a 1. Ateromatosis cálcica de arterias coronarias. Leve dilatación aneurismática de aorta descendente. En la región proximal mide 42 mm y en la región media 34 mm. Resto de grandes vasos mediastínicos de trayecto y calibre conservados. Placas parietales calcificadas en aorta y troncos supraorticos. Adenopatías supraclaviculares bilaterales, mas evidente a derecha conformando un conglomerado de 36 mm de diámetro. Adenopatías mediastínicas que forman conglomerados principalmente paratraqueales, que comprimen y estenosan la rama derecha de la arteria pulmonar y la vena cava superior derechas e izquierdas. También se observan adenopatías hiliares bilaterales. Fracturas antiguas de la 10º y 11º costillas derechas. No se observan lesiones óseas de aspecto agresivo. Lesiones focales renales y en el bazo.

Impresión:
Masa apical derecha de aspecto neoplásico. Nódulos pulmonares bilaterales compatibles con implantes secundarios. Adenopatias hiliares y mediastínicas ipsi y contralaterales. Estenosis de arteria pulmonar derecha y vena cava superior. Adenopatias supraclaviculares. Enfisema pulmonar asociado a fibrosis. Leve derrame pleural y pericardico. Cardiomegalia con signos de sobrecarga derecha. Dilatación aneurismática de la aorta descendente. Lesiones focales esplénica y renales.